TC DE TÓRAX

HALLAZGOS:
Examen técnicamente adecuado, con buena opacificación de la arteria pulmonar y sus ramas. No se observan defectos de llene en el árbol arterial pulmonar compatibles con trombos. Tronco de la arteria pulmonar de 26 mm de diámetro. Cámaras cardiacas de tamaño conservado, con relación VD/VI < 1. Grandes vasos mediastínicos sin alteraciones. En el borde mediastinal derecho, en situación perihiliar, se identifica una lesión masiforme de 39 x 34 mm, que impresiona comprometer y obliterar el bronquio para el segmento apical, determinando una atelectasia del segmento apical del LSD. Adenopatías paratraqueales inferiores derechas de hasta 15 mm. Superficies pleurales y pericardio sin alteraciones. Esqueleto torácico sin lesiones destructivas

IMPRESIÓN:
Examen sin evidencias para tromboembolismo pulmonar. Lesión masiforme perihiliar derecha que oblitera el bronquio para el segmento apical del LSD, determinando atelectasia del mismo segmento, de aspecto neoplásico como primera posibilidad. Adenopatías paratraqueales inferiores izquierdas.